Hallazgos: Estudio limitado por artefacto de movimiento respiratorio. Vía aérea central permeable. Nódulo pulmonar sólido de 12 mm en el lóbulo medio (imagen 145). Moderado derrame pleural bilateral asociado a atelectasia pasiva parcial de lóbulos inferiores. Corazón de tamaño normal, grandes vasos del mediastino de configuración habitual, no se demostró adenopatías hiliares o mediastínicas. Vía venosa derecha con extremo distal en tronco venoso ipsilateral. Algunas placas pleurales calcificadas. No observo lesión ósea destructiva.
Impresión: Nódulo pulmonar que en el contexto plantea implante secundario. Derrame pleural bilateral de moderada cuantía, atelectasia basal.